Tomografía computada de tórax

Hallazgos:
Árbol traqueo-bronquial principal permeable. Engrosamiento difuso de las paredes bronquiales Algunas opacidades en vidrio esmerilado, asociado a múltiples nódulos pulmonares bilaterales, de distribución centrolobulillares, algunos de ellos en configuración de árbol en brote, de mayor predominio hacia la periferia, bases pulmonares y a derecha. Pequeño nódulo pulmonar sólido, en el segmento apicoposterior del lóbulo superior izquierdo (imagen 115), ovalado, de bordes lisos, mide 4 mm en su eje mayor. No se observan otros nódulos mayores a 4 mm. No se observan imágenes de condensación. Superficies pleurales y pericardio sin alteraciones. No se observa derrame pleural. Corazón de tamaño normal. Grandes vasos mediastinicos de trayecto y calibre normales. Ateromatosis cálcica aortica. No se observan linfonodos mediastínicos aumentados de tamaño. No se observa adenopatías supracalviculares ni axilares. Esqueleto torácico sin lesiones traumáticas ni infiltrativas evidentes. Espondilosis multisegmentaria, más acentuado en región dorsal media

Impresión:
Extensa alteración difusa de aspecto inflamatorio-exudativo de la vía aérea. Nódulo pulmonar izquierdo de naturaleza indeterminada. Ateromatosis cálcica aortica.